Hallazgos:
Vía aérea principal permeable. Múltiples opacidades en vidrio esmerilado con engrosamiento de los septos intralobulillares y que comprometen todos los lóbulos pulmonares, de distribución predominantemente periférica, asociado a focos de condensación en el segmento posterior del LSD y en los segmentos basales posteriores de ambos lóbulos inferiores. No se observa nódulos pulmonares sospechosos. No se identifica derrame pleural. Grandes vasos mediastínicos de calibre normal. Corazón de tamaño normal, no se observa derrame pericárdico. Linfonodos mediastínicos de tamaño normal. No se observa lesiones óseas de aspecto agresivo.

Impresión diagnóstica:
Hallazgos altamente sospechosos de neumonía COVID 19.